Tomografía computada de tórax

Hallazgos:
Árbol traqueo-bronquial principal permeable. Enfisema paraseptal substancial con bulas de hasta 30 mm y centroacinar leve. Tenue retículo subpleural y opacidades en vidrio esmerilado en el aspecto posterior y diafragmático de lóbulos inferiores, mayor a derecha, y en relación a la cisura mayor a derecha, que persisten en prono. No se observa imágenes de condensación ni nódulos sospechosos. Nódulo en vidrio esmerilado de 4 mm en segmento basal lateral del LID (imagen 261). Superficies pleurales y pericardio sin alteraciones. Corazón de tamaño normal. Grandes vasos mediastínicos de trayecto y calibre normales. No se observan linfonodos mediastínicos aumentados de tamaño. Esqueleto torácico sin lesiones de aspecto agresivo. Cambios degenerativos multisegmentarios de la columna dorsal. Dilatación de la vía biliar extrahepática hasta 12 mm. Angiomiolipoma renal derecho de 5 mm.

Impresión diagnóstica:
Enfisema pulmonar y escasos elementos fibróticos asociados al hábito tabáquico. Dilatación de la vía bilir extrahepática sin factor evidente en este estudio. Pequeño angiomiolipoma renal derecho.